HALLAZGOS:
Árbol tráqueo-bronquial principal permeable. Grandes vasos mediastínicos de trayecto y calibre normal. Escaso enfisema paraseptal y centroacinar. En ambos vértices pulmonares se observan pequeñas densidades lineales, acompañadas de algunos nódulos calcificados. No se observa derrame pleural. No se observa linfonodos mediastínicos aumentados de tamaño. Corazón de tamaño normal.

IMPRESIÓN DIAGNÓSTICA:
Enfisema pulmonar y lesiones de aspecto residual en los lobulos superiores. Nódulos calcificados de aspecto benigno.